Informe de TC de tórax

Antecedentes:
Sospecha de tromboembolismo pulmonar.

Hallazgos:
Leve artefacto por movimiento cardíaco. Adecuado contraste de la arteria pulmonar. No se observa defectos de llene en sus ramas principales sugerentes de trombos. Corazón de tamaño normal, con adecuada relación entre sus cámaras. No se observa derrame pericárdico. El tronco arteria pulmonar es de calibre normal, mide 26 mm. Aorta torácica de calibre normal, permeable. No se identifica adenopatías mediastínicas. No se observa derrame pleural. Vía aérea principal permeable. No se observa focos de condensación ni nódulos pulmonares sospechosos. Esqueleto torácico sin lesiones traumáticas ni infiltrativas. Pequeña hernia hiatal por deslizamiento.

Impresión diagnóstica:
Sin evidencias de tromboembolismo pulmonar. Pequeña hernia hiatal.